Tomografía computada de tórax
Hallazgos: Se contrasta en forma adecuada la arteria pulmonar y sus ramas. El tronco de la arteria pulmonar se observa de calibre normal. No se identifica defectos de llene sugerentes de trombo, hasta ramas segmentarias. Cámaras cardiacas de tamaño normal. Relación VD/VI menor a 1. Árbol tráqueo-bronquial principal permeable. Grandes vasos mediastínicos de trayecto y calibre normal. Extensos focos de condensación con broncograma aéreo en ambos lóbulos inferiores y segmento posterior del lobulo superior derecho. No se observa derrame pleural. Linfonodo paratraqueal derecho superior, de 18 mm de diámetro.
Impresión: Examen negativo para tromboembolismo pulmonar. Focos de condensación en ambos lóbulos inferiores y segmento posterior del lobulo superior derecho. Por su ubicación gravitatorio dependiente, cabe plantear la posibilidad de neumonia por aspiración.